Informe de TC de tórax
Hallazgos: Árbol traqueo-bronquial principal permeable. Múltiples áreas de vidrio esmerilado y focos de condensación de distribución periférica y algunos con morfología redondeada, que comprometen todos los lóbulos pulmonares, de predominio en lóbulos inferiores. No se identifican nódulos de aspecto sospechoso. Superficies pleurales y pericardio sin alteraciones. Corazón de tamaño normal. Grandes vasos mediastínicos de trayecto calibre normal. Ateromatosis aórtica y coronaria. Como variante se observa arco aórtico bovino. No se identifican linfonodos mediastínicos mayores de 10 mm. No se observan lesiones óseas de aspecto sospechoso. En los segmentos visibles del abdomen destaca disminución difusa de la densidad del parénquima hepático y divertículos de colon sin signos de complicación.
Impresión diagnóstica: Neumonía multifocal con patrón típico para COVID-19. Esteatosis hepática. Divertículos de colon sin signos de complicación.